INFORME DE TC DE TÓRAX
HALLAZGOS: Estómago ascendido, sin colecciones adyacentes, con cambios postquirúrgicos y clips de sutura metálica periesofágicos sin cambios. Prótesis in situ. Tubo traqueal con su extremo a 35 mm de la carina. Catéter venoso central yugular derecho, con extremo distal en VCS. Tráquea y bronquios principales permeables, los bronquios para los segmentos basal posterior y basal lateral del lóbulo inferior izquierdo presentan contenido hipodenso endoluminal. Dos tubos pleurales derechos sin cambios de posición, uno con su extremo en el vértice y el otro en el segmento superior del lóbulo inferior. Condensación y atelectasia de los segmentos basales posterior y lateral del lóbulo inferior izquierdo. Atelectasia cicatricial del LM, sin cambios significativos. Atelectasias subsegmentarias en el lóbulo inferior derecho y língula inferior. Han aparecido 2 lóculos de derrame en el aspecto posterior del tercio medio del hemitorax izquierdo que no estaban presentes en el examen previo. Derrame pleural izquierdo sin cambios significativos respecto a estudio previo. Neumotórax loculado en la cisura menor e hidroneumotórax loculado a derechos. Pericardio sin cambios. Corazón de tamaño normal. Ateromatosis cálcica aórtica. Calcificaciones en anillo de válvula aórtica. Grandes vasos mediastínicos de calibre y trayecto normal. No se observa linfonodos mediastínicos aumentados de tamaño. Sonda enteral avanzada a estomago
IMPRESIÓN: Condensación y atelectasia de los segmentos basales posterior y lateral del lóbulo inferior izquierdo de aspecto inflamatorio-infeccioso, con contenido hipodenso en los bronquios de los segmentos basales posterior y lateral. Han aparecido 2 lóculos de derrame en el hemitorax izquierdo. Resto sin cambios significativos.